HALLAZGOS: Árbol traqueo-bronquial principal permeable. Tenue engrosamiento bronquial de predominio en ambos lóbulos superiores. No han aparecido imágenes de condensación ni nódulos. Bandas atelectásicas basales a derecha, ya presentes en estudio previo. Superficies pleurales y pericardio sin alteraciones. Corazón de tamaño normal. Grandes vasos mediastínicos de trayecto y calibre normales. No se observan linfonodos mediastínicos aumentados de tamaño. Linfonodo epicardiofrénico de 7 mm, sin cambios. Esqueleto torácico sin lesiones de aspecto agresivo. Espondilosis dorsal media.
IMPRESIÓN: Estudio sin hallazgos de significado patológico.